INFORME DE TC DE TÓRAX
HALLAZGOS: Dos pequeños nódulos pulmonares que se visualizaban en estudio previo actualmente no se observan. El resto de los nódulos permanece sin cambios de morfología y tamaño. No han aparecido otros nódulos. No se observan focos de condensación ni signo de enfermedad intersticial. Grandes vasos de configuración y calibre normal. Ateromatosis aórtica. Corazón de tamaño normal. No se observan linfonodos hiliares o mediastínicos aumentados de tamaño. Glándulas suprarrenales normales.
IMPRESIÓN: Pequeños nódulos pulmonares sin cambios significativos al comparar con estudio previo. Dos de ellos ya no se observan. Ateromatosis aórtica.